Hallazgos: Árbol traqueo-bronquial principal permeable. Pulmones adecuadamente insuflados, sin imágenes de condensación ni nódulos. Atelectasia subsegmetaria basal izquierda. Derrame pleural laminar izquierdo. Pericardio sin alteraciones. Corazón de tamaño normal. Grandes vasos mediastínicos de trayecto y calibre normales. El tronco de la arteria pulmonar mide29 mm. Ateromatosis cálcica de la aorta y troncos supraaórticos. No se observan linfonodos mediastínicos aumentados de tamaño. Fracturas desplazadas del 4º, 5º, 6º, 7º y 8º arcos costales posteriores izquierdos. Además se observan otros rasgos de fractura en el 5º, 6º y 7º arcos costales, en situación anterior a las descritas previamente, con formación de puentes óseos, reflejando consolidación en evolución. Nódulo tiroideo derecho de 10 mm. Esteatosis hepática
Impresión diagnóstica: Fractura desplazada del 4º, 5º, 6º, 7º y 8º arco costal posterior izquierdo, sin complicaciones intratorácicas. Fractura del 5º, 6º y 7º arco costal izquierdo, de aspecto antiguo. Derrame pleural laminar izquierdo. Ateromatosis aoórtica.